Informe de TC de tórax
Hallazgos: Árbol traqueo-bronquial principal permeable. No se identifica imágenes de condensación. Bandas atelectásicas bibasales. Leve aumento de tamaño de los nódulos pulmonares sólidos ubicados en el segmento basal posterior del LID, mide 8 mm (imagen 288) y previamente 6 mm (imagen 284) y en el segmento basal lateral del LID, mide 7 mm (imagen 262) y previamente 6 mm (imagen 255). Resto de los nódulos sin cambios significativos. Leve enfisema centrolobulillar sin cambios. Superficies pleurales y pericardio sin alteraciones. Corazón de tamaño normal. Grandes vasos mediastínicos de trayecto y calibre normales. No se observa linfonodos mediastínicos aumentados de tamaño. Esqueleto torácico sin lesiones traumáticas ni infiltrativas evidentes.
Impresión: Leve aumento de tamaño de dos nódulos pulmonares del LID, el resto de los nódulos bilaterales no presenta cambios significativos. Resto del examen sin variaciones.